Informe de TC de tórax

Descripción de hallazgos:
Árbol traqueobronquial principal permeable. Pulmonares adecuadamente insuflados, sin imágenes de condensación. Nódulo pulmonar de 5 mm en segmento basal posterior del lóbulo inferior izquierdo (imagen 204). Superficies pleurales y pericardio sin alteraciones. Corazón de tamaño normal. Grandes vasos mediastínicos de trayecto y calibre normales. No se observan linfonodos mediastínicos aumentados de tamaño. Esqueleto torácico sin lesiones traumáticas ni destructivas.

Impresión diagnóstica:
Nódulo pulmonar izquierdo de naturaleza indeterminada.